HALLAZGOS: Árbol tráqueo bronquial permeable. Pulmones adecuadamente insuflados, sin imágenes de condensación ni nódulos. Superficies pleurales y pericardio sin alteraciones. Corazón de tamaño normal. Grandes vasos mediastínicos de trayecto y calibre normales. No se observan linfonodos mediastínicos aumentados de tamaño. Costilla cervical izquierda. Esqueleto torácico sin lesiones traumáticas ni infiltrativas evidentes. Hemangiomas hepáticos.
IMPRESIÓN: Examen sin evidencias de diseminación intratorácica del primario conocido. Hemangiomas hepáticos.